TC de tórax

Hallazgos:
Defectos de llene en ramas arteriales pulmonares para los segmentos basal anterior y medial de lóbulo inferior derecho, compatible con trombos. Tronco de la arteria pulmonar de calibre normal. Cámaras cardíacas de tamaño conservado. Vía aérea principal permeable. En el segmento anterior del LSI, se identifica una masa de aspecto neoplásico, de bordes irregulares, con densidad heterogénea , que mide 43 x 32 x 40 mm sus diámetro principales ,que realza , contacta la pared torácica anterior y los vasos mediastínicos adyacentes, los cuales se aprecian permeables sin comprometer las corticales oseas adyacente ,. Esta lesión se extiende al mediastino superior y anterior, y contacta la pared torácica anterior y los vasos mediastínicos adyacentes, los cuales se aprecian permeables. Se observa otra masa de similares características, ubicada en la periferia del segmento anterior del LSD , que mide 19 x 33 x 30 mm principales. Múltiples nódulos sólidos en el resto del parénquima , que impresionan corresponder a implantes secundarios Densidades reticulares bilaterales, subpleurales y de predominio en ambas bases. Se asocian a bronquiolectasias por tracción, panal y disminución de volumen en los lóbulos inferiores Enfisema paraseptal de lóbulos superiores, mayor a derecha. Hay focos vidrio esmerilado peribronquiovasculares en los lóbulos superiores de hasta 22 mm Conglomerados adenopaticos perihiliares , subcarinales, para traqueales superiores e inferiores , el mayor compromete el hilio izquierdo, mide 75 mm , envolviendo los vasos para los lóbulos superiores , sin amputarlos Corazón de tamaño normal. No se observa derrame pleural ni neumotórax. Grandes vasos mediastínicos de trayecto y calibre normal. No se identifican signos de disección , dilatación aneurismática ni hematoma intramural en la aorta torácica

Impresión diagnóstica:
Tromboembolismo pulmonar que compromete ramas segmentarias para el LID,, sin signos de sobrecarga ventricular derecha. Masa de aspecto neoplásico en el segmento anterior del LSI asociado a múltiples nódulos pulmonares bilaterales y compromiso adenopatico mediastino Enfermedad pulmonar intersticial fibrosa , con signos de UIP asociada a enfisema.